Tomografía computada de tórax

Hallazgos:
Árbol tráqueo-bronquial principal permeable. No se observa focos de condensación ni nódulos sospechosos. Superficies pleurales y pericardio sin alteraciones. Corazón de tamaño normal. Grandes vasos mediastínicos de trayecto y calibre normales. No se observa linfonodos mediastínicos mayores a 10 mm. Pequeña hernia hiatal por deslizamiento. Esqueleto torácico sin lesiones traumáticas ni destructivas. Tiroides con un nódulo hipodenso de 16 mm a derecha.

Impresión diagnóstica:
Control de cáncer de colon sin evidencias de diseminación intratorácica. Nódulo tiroideo derecho. Pequeña hernia hiatal por deslizamiento.